TC de tórax

Antecedentes:
Dolor abdominal. Neoplasia mamaria operada año 2006

Hallazgos:
Tráquea y bronquios permeables. No se observan focos de condensación o nódulos sospechosos. No se observa derrame pleural. Aorta torácica y arteria pulmonar de calibre conservado. Corazón de tamaño normal. No se observan adenopatías hiliares o mediastínicas. Linfonodos cervicales inferiores y axilares normales. Estructura ósea sin lesiones destructivas o infiltrativas. Mastectomía izquierda y reconstrucción mamaria.

Impresión:
Examen sin hallazgos significativos.